Informe de TC de tórax
Hallazgos: Aorta torácica de calibre y trayecto conservados en todos sus segmentos, con algunas placas ateromatosas mixtas, más evidentes a nivel del cayado y también a los troncos supraaórticos. Principales medidas de la aorta: Segmento Medida (mm) Anillo valvular aórtico 28 Porción sinusal 39 Unión sino-tubular 33 Aorta ascendente 38 Arco aórtico 37 Aorta descendente 35 Aorta infradiafragmática 27 Aorta a la altura del tronco celíaco 26 Aorta a la altura de la arteria mesentérica superior 25 Aorta a la altura de las arterias renales 25 Aorta infrarrenal 23 Tronco de la arteria pulmonar de 28 mm de diámetro. Corazón levemente aumentado de tamaño. Leve derrame pericárdico. Linfonodos mediastínicos de tamaño normal. Superficies pleurales y pericardio sin alteraciones. Árbol traqueo-bronquial principal permeable, con leve engrosamiento peribronquial Foco de atenuación en vidrio esmerilado en el segmento basal posterior del lóbulo inferior derecho, con leve engrosamiento de los septos. Leve enfisema pulmonar paraseptal, más evidente en ambos ápex. No se observa derrame pleural. Esqueleto torácico sin evidencia de lesiones destructivas.
Impresión diagnóstica: Sin evidencia de síndrome aórtico agudo. Ateromatosis aórtica y de vasos supraaórticos. Foco de atenuación en vidrio esmerilado basal derecho que puede estar en contexto inflamatorio - Infeccioso. Leve enfisema pulmonar paraseptal.